Tomografía computada de tórax
Hallazgos: Se obtiene adecuado contraste del tronco pulmonar y sus ramas, no identificándose defectos de llene sugerentes de trombo hasta ramas segmentarias. El tronco pulmonar mide 28 mm previo a su bifurcación. El corazón presenta adecuado tamaño, en especial la relación ventrículo derecho-ventrículo izquierdo es menor a 1. Aorta de trayecto y calihre dentro de límites normales con algunas placas de ateroma cálcico. Linfonodos mediastínicos e hiliares calcificados, sin identificarse linfonodos mayores a 10 mm. Arbol traqueobronquial permeable. Se observan algunas imágenes de enfisema centrolobulillar en ambos pulmones y un nodulo calcificado en la lingula, No se observan áreas de condensación parenquimatosa, neumotórax ni derrame pleural.
Impresión diagnóstica: Examen negativo para TEP.